Hallazgos:
Arbol traqueobronquial permeable, de calibre normal. Parénquima pulmonar de estructura conservada, sin focos de condensación. Opacidad nodular de morfología poliédrica adyacente a la cisura menor, de aspecto benigno. Nódulo de 4,5 mm en el LID (imagen 99). Superficies pleurales normales. Grandes vasos del mediastino de trayecto y calibre conservado. Placas de calcio en la pared aórtica. Stent en la DA. Corazón de tamaño normal. No se observan linfonodos hiliares o mediastínicos aumentados de tamaño. Glándula tiroides de estructura levemente heterogénea. No se identifican lesiones óseas.

Impresión:
Examen sin hallazgos sugerentes de enfermedad pulmonar intersticial. Pequeño nódulo pulmonar derecho de naturaleza indeterminada. Se sugiere controlar en plazo no mayor de un año. Aterosclerosis aórtica y coronaria.